Tomografía computada de tórax
Hallazgos: Se obtiene adecuado contraste a nivel de arteria pulmonar. Arteria pulmonar y sus ramas lobares y segmentarias permeables, de calibre y trayecto conservados, sin imágenes intraluminales sugerentes de trombos. Tronco de la arteria pulmonar de un diámetro máximo de 30 mm. Relación ventrículo derecho ventrículo izquierdo menor a 1. Aorta de calibre normal y permeable. Tiene calcificaciones parietales. Corazon aumentado de tamaño con calcificaciones coronarias. No observo linfonodos mediastinicos aumentados de tamaño. Tráquea y bronquios principales permeables. Moderado derrame pleural bilateral.
Impresión: Examen negativo para TEP. Moderado derrame pleural bilateral. Ateromatosis calcica aortica y coronaria. Cardiomagalia.